Informe de TC de tórax
Antecedentes: Inmunosupresión. Sepsis. Tuberculosis diseminada. Síndrome de reconstitución inmune.
Hallazgos: Tubo traqueal bien situado. Tráquea y bronquios permeables. Incontables nódulos pulmonares, bilaterales, con aspecto de una diseminación miliar. Condensación posterior en el lóbulo superior derecho. Condensación en ambos lóbulos inferiores con broncograma aéreo y derrame pleural leve, algo mayor a derecha. No se observan signos sugerentes de necrosis pulmonar. Aorta torácica y arteria pulmonar de calibre conservado. Vía venosa derecha con extremo en vena cava superior. La vía venosa izquierda con su extremo en el cayado de la vena ácigos. Corazón dentro de límites normales. Sonda enteral avanzada abdomen. No se observan adenopatías mediastínicas o hiliares. Estructura ósea sin lesiones. Leve enfisema de pared torácica anterosuperior.
Impresión: Patrón micronodular bilateral con aspecto de una diseminación miliar. Focos de condensación de predominio en los lóbulos inferiores. Leve derrame pleural bilateral.